TOMOGRAFÍA COMPUTADA DE TÓRAX
HALLAZGOS: Aorta torácica permeable y de calibre conservado en todos los segmentos, presenta enfermedad ateromatosa difusa parcialmente calcificada. No se observa flap de disección ni hematoma intramural, tampoco cambios inflamatorios perivasculares. Troncos supraaórticos permeables, con placas ateromatosas parietales; en el origen de la arteria subclavia izquierda se observa un trombo hipodenso central parcialmente oclusivo, la arteria está permeable hacia distal pero es de menor calibre que lo habitual. Tronco celíaco y arteria mesentérica superior permeables. Tronco de la arteria pulmonar de calibre normal, mide 27 mm, sin trombos en sus ramas principales. Corazón de tamaño normal, no se observa derrame pericárdico. Calcificaciones en arterias coronarias. No se identificaron adenopatías ni derrame pleural. Venas yugulares, braquiocefálicas y vena cava superior permeables. Vía aérea principal permeable, secreciones en el lumen de la tráquea y bronquio fuente derecho. No se observa focos de condensación. Nódulo pulmonar sólido de 9 mm de bordes bien definidos, adosado a la pleura mediastínica, en el segmento apical del lóbulo superior derecho (imagen 111). Algunas bandas parenquimatosas posiblemente atelectásicas bilaterales. Sin lesiones óseas de carácter agresivo. Pequeñas calcificaciones mamarias izquierdas. Quiste exofítico renal derecho. Calcificaciones pancreáticas, que predominan en la cabeza. Mínima dilatación de la vía biliar intrahepática.
IMPRESIÓN DIAGNÓSTICA: Enfermedad ateromatosa aortocoronaria y de troncos supraaórticos, con trombo parcialmente oclusivo en el origen de la arteria subclavia izquierda, según lo descrito. Nódulo pulmonar en el lóbulo superior derecho, de naturaleza indeterminada.